Tomografía computada de tórax
Descripción de hallazgos: Árbol traqueo-bronquial principal permeable. No se observa imágenes de condensación ni nódulos sospechosos. Pequeños nódulos de 2 mm en la periferia de lóbulos superiores, inespecíficos, sin cambios. Finas atelectasias subsegmentarias en língula y lóbulo inferior izquierdo. Superficies pleurales y pericardio sin alteraciones. Corazón aumentado de tamaño. Aumento de calibre del tronco de la arteria pulmonar, mide 31 mm. Placas de ateroma calcificadas parietales aórticas, en troncos supraaórticos y en arterias coronarias. No se observan adenopatías mediastínicas ni hiliares. Aumento de tamaño de la glándula tiroides, con múltiples nódulos, algunos parcialmente calcificados, sin variaciones significativas. Marcapasos en región pectoral izquierda con electrodos con extremos distales en aurícula y ventrículo derechos. Fracturas del cuarto y quinto arcos costales anteriores derechas, consolidadas. No se observa lesiones óseas destructivas.
Impresión: Examen sin evidencias de procesos inflamatorio-infeccioso actual. De leve aumento calibre de la arteria pulmonar. Ateromatosis aorto-coronaria. Bocio nodular, sin cambios.